TOMOGRAFÍA COMPUTADA DE TÓRAX

DESCRIPCIÓN DE HALLAZGOS:
Se logra adecuado contraste a nivel de arteria pulmonar y ramas segmentarias. No se observan defectos de llene sugerentes de trombos en las ramas arteriales pulmonares principales y segmentarias. Arteria pulmonar a nivel de la bifurcación de calibre normal. Restantes grandes vasos mediastínicos de trayecto y calibre normal. Cámaras cardiacas de tamaño normal, sin desviación de septo y con relación VD/VI menor a 1. Árbol tráqueo-bronquial principal permeable. No se identifican focos de condensación ni nódulos de aspecto sospechoso. Atelectasias subsegmentarias bibasales. No hay derrame pleural ni pericárdico. No se observa linfonodos mediastínicos aumentados de tamaño. Fractura de la cuarta unión condrocostal derecha.

IMPRESIÓN:
Examen negativo para tromboembolismo pulmonar. Fractura de la cuarta unión condrocostal derecha.